Tomografía computada de tórax

Descripción de hallazgos:
Hipoinsuflación pulmonar y artefacto de movimiento hacia las bases. Se logra adecuada opacificación de la arteria pulmonar y de sus ramas principales, no identificando defectos de llene en el árbol arterial pulmonar sugerente de tromboembolismo. Corazón aumentado tamaño, con dilatación auricular izquierda. Relación VD / VI menor de 1. Tronco de la arteria pulmonar dilatado, mide hasta 36 mm. Tortuosidad de las ramas segmentarias de la arteria pulmonar. Aorta torácica aumentada de calibre en segmento ascendente, donde mide hasta 42 mm. A nivel del arco mide 32 mm y en segmento descendente de calibre normal, mide 29 mm. Ateromatosis mixta aórtica, al menos moderada en el arco y en aorta descendente. En este estudio no dirigido, en tercio proximal de la aorta descendente se identifica parcialmente lo que puede corresponder a una placa ateromatosa vulnerable o ulcerada. Troncos supraaórticos marcadamente elongada con algunas calcificaciones, de calibre conservado. Pericardio fino, sin derrame. Derrame pleural laminar bilateral. Adenopatías hiliares derechas, inespecíficas. Linfonodo paratraqueal derecho calcificado. Árbol tráqueo-bronquial principal permeable. Opacidades en vidrio esmerilado difuso y algunos focos de relleno alveolar de distribución central y perihiliar con respeto de la periferia y asociado a engrosamiento liso septal bilateral y del plano cisural. Atelectasias en el aspecto posterior del lóbulo superior izquierdo y en ambos lóbulos inferiores. Bronquiectasias en el lóbulo superior derecho. Imagen quística de 13 mm en segmento posterior del lóbulo superior derecho. Nódulo calcificado en segmento apical de LSD, benigno. Esqueleto torácico sin lesiones agresivas evidentes. Cambios degenerativos en columna dorsal.

Impresión:
Estudio sin evidencia de tromboembolismo pulmonar. Hallazgos descritos de aspecto congestivo pulmonar. Un origen inflamatorio infeccioso parece poco probable. Derrame pleural laminar bilateral. Signos de hipertensión pulmonar. Dilatación auricular izquierda. Dilatación de la aorta ascendente, ateromatosis aórtica mixta con imagen sospechosa de placa vulnerable en aorta descendente. Bronquiectasias en LSD.